TC DE TÓRAX

DESCRIPCIÓN DE HALLAZGOS:
Árbol tráqueo-bronquial principal permeable. Imagen de aspecto sésil de 2 mm en la tráquea, que no se moviliza con la tos. Grandes vasos mediastínicos de trayecto y calibre normal. Pulmones bien insuflados, sin imágenes de condensación. Opacidad nodular de 3 mm subpleural en el segmento superior del lóbulo inferior izquierdo. Nódulos calcificados del segmento posterior del lóbulo superior derecho y del segmento basal lateral del lóbulo inferior derecho de aspecto benigno. No se observa derrame pleural. No se observa linfonodos mediastínicos aumentados de tamaño. Corazón de tamaño normal.

IMPRESIÓN DIAGNÓSTICA:
Opacidad nodular izquierda pequeña, de naturaleza indeterminada. Pequeño nódulo traqueal, inespecífico.